Tomografía computada de tórax
Hallazgos: Examen limitado por artefacto de movimiento respiratorio. Árbol tráqueo-bronquial principal permeable, contenido parcial de partes blandas que puede corresponder a secreciones. Pulmones regularmente insuflados. No se observa focos de condensación pulmonar. Nódulo calcificado de 4mm en el lóbulo superior derecho. Derrame pleural bilateral de leve cuantía. Grandes vasos mediastínicos de trayecto y calibre normal. Algunos linfonodos mediastínicos parcialmente calcificados. Corazón de tamaño normal, sin signos de derrame pericárdico. Aorta de calibre normal, con placas ateromatosas cálcicas a nivel del cayado. Nódulo tiroideo derecho calcificado de 18mm.
Impresión diagnóstica: Ateromatosis aórtica. Derrame pleural bilateral, laminar. Nódulo tiroideo derecho de 18mm.